HALLAZGOS:
Árbol traqueo-bronquial principal permeable. Pulmones adecuadamente insuflados, sin imágenes de condensación. Pequeño nódulo calcificado, basal posterior del LII, que mide 3,4 mm. Superficies pleurales y pericardio sin alteraciones. Grandes vasos mediastínicos sin alteraciones. Linfonodos mediastínicos de tamaño normal. Corazón de tamaño normal Esqueleto torácico sin lesiones.

IMPRESIÓN:
Pequeño nódulo calcificado, basal posterior del LII. Resto del estudio sin hallazgos significativos. .